Hallazgos: Examen limitado por artefacto de movimiento durante la adquisición. Árbol tráqueo-bronquial principal permeable. Grandes vasos mediastínicos de trayecto y calibre normales. Pulmones sin imágenes de condensación. Persiste nódulo de 2 mm en el segmento basal ántero-medial del lóbulo inferior izquierdo, sin cambios. No se observa aparición de nuevos nódulos de aspecto sospechoso. No se observa derrame pleural. Linfonodo mediastínico subaórtico de 10 mm, sin cambios. Corazón de tamaño normal.
Impresión diagnóstica: Examen sin cambios significativos.